TC de tórax
Hallazgos: No se observan defectos de llene en el árbol arterial pulmonar compatibles con trombos. Tronco de la arteria pulmonar de 23 mm de diámetro. Cámaras cardiacas de tamaño conservado, con relación VD/VI < 1. Grandes vasos mediastínicos sin alteraciones. Placas ateromatosas calcificadas aórticas. Se observa neumomediastino en relación al aspecto lateral derecho del tercio superior esófago torácico el que presenta edema de su pared. No se observan linfonodos mediastínicos aumentados de tamaño. Superficies pleurales y pericardio sin alteraciones. Árbol traqueo-bronquial principal permeable. Bronquiectasias varicosas en el segmento basal posterior del lóbulo inferior izquierdo. No se observan imágenes de condensación. Se observan 2 nódulos de 5 mm en el segmento basal lateral del LID (imagen 106/221) y en el segmento medial del lóbulo medio (imagen 119/221). Esqueleto torácico sin lesiones traumáticas ni infiltrativas evidentes.
Impresión diagnóstica: Examen sin evidencias de tromboembolismo pulmonar. Neumomediastino. Bronquiectasias varicosas en el segmento basal posterior del lóbulo inferior izquierdo. Nódulos pulmonares de aspecto indeterminado en el segmento basal lateral del LID y en el segmento medial del lóbulo medio. Ateromatosis aórtica.